TC de tórax

Hallazgos:
Examen técnicamente adecuado, con buena opacificación de la arteria pulmonar y sus ramas. No se observan defectos de llene en el árbol arterial pulmonar compatibles con trombos. Tronco de la arteria pulmonar de 37 mm de diámetro. Cámaras cardiacas aumentadas de tamaño, a expensas de cavidades izquierdas, con relación VD/VI < 1. Pericardio sin alteraciones. Grandes vasos mediastínicos sin alteraciones. Ateromatosis aórtica y de arterias coronarias. Adenopatías mediastínicas de hasta 17 mm paratraqueal derecha e hiliares derechas. Árbol traqueo-bronquial principal permeable. Focos de condensación y atelectasias pasivas basales bilaterales. Nódulos pulmonares derechos de hasta 9 mm. Nódulo de 2,7 mm en el segmento basal anteromedial del LII. Engrosamiento del intersticio axial y periférico. Derrame pleural leve bilateral. Esqueleto torácico sin lesiones traumáticas ni infiltrativas evidentes. Tubo traqueal a 30 mm de la carina.

Impresión:
Examen sin evidencias de tromboembolismo pulmonar. Nódulos pulmonares indetrminadas Adenopatías hiliares y mediastínicas inespecíficas, pueden ser reactivas. Focos de condensación bilaterales. Signos de edema pulmonar. Derrame pleural leve bilateral. Dilatación del tronco de la arteria pulmonar. Cardiomegalia, a expensas de cavidades izquierdas. Ateromatosis aórtica y de arterias coronarias.